TC de tórax

Descripción de hallazgos:
Tráquea y bronquios principales permeables. No se identifican imágenes de condensación ni nódulos de carácter sospechoso en el parénquima pulmonar. Áreas aisladas de enfisema centro lobulillar en el lóbulo superior izquierdo. Algunas bandas atelectásicas en ambos lóbulos inferiores. Grandes vasos mediastínicos de calibre y trayecto conservado. Signos de ateromatosis, con placas hipodensas en el cayado aórtico y aorta descendente. No se identifican nódulos linfonodos hiliares ni mediastínicos aumentados de tamaño. Corazón de tamaño normal. Pericardio sin alteraciones. No se observa derrame pleural ni neumotórax. El hígado se observa disminuido de tamaño en forma difusa, de contornos nodulares. En el segmento hepático II se identifica lesión focal isodensa al parénquima de aproximadamente 38 mm, ya descrita en estudio tomográfico de abdomen realizado en el mes de Marzo. TIPS portal sin cambios. Lesión quística en relación a proceso uncinado del páncreas, sin cambios. Quiste renal de aspecto simple, de 19 mm, en el tercio inferior del riñón derecho, sin cambios. Esqueleto óseo torácico sin alteraciones significativas.

Impresión:
Examen sin evidencia de diseminación intratorácica de la enfermedad de base. Signos de daño hepático crónico, lesiones focales hepáticas, lesión del proceso uncinado del páncreas y quiste renal derecho, sin cambios respecto a tomografía computada de abdomen y pelvis del 3 de Marzo del 2014.